Antecedentes: Cáncer de ovario etapa IV en QMT, se compara con exámenes previos, último de diciembre de 2019.
Hallazgos: Tráquea y bronquios principales permeables. No se observa nódulos pulmonares. Superficie pleural lisa. Reservorio de quimioterapia pectoral derecho con extremo distal del catéter en vena cava superior. Grandes vasos mediastínicos de trayecto y calibre normal. Corazón de tamaño normal, no se observa derrame pericárdico. No se observa linfonodos mediastínicos aumentados de tamaño..
Impresión diagnóstica: Sin evidencia de diseminación torácica.